Informe de TC de tórax

Hallazgos:
Árbol traqueo-bronquial principal permeable. Leve enfisema paraseptal. Nódulo pulmonar sólido de 3 mm en segmento posterior del lóbulo superior derecho (imagen 163). Nódulo pulmonar sólido de 7 mm en el segmento basal lateral del lóbulo inferior derecho (imagen 264). Otros nódulos pulmonares benignos calcificados, el mayor en el segmento superior del lóbulo inferior derecho (imagen 196) presenta adyacente una imagen parenquimatosa de aspecto cicatricial. Pequeño engrosamiento pleural izquierdo en el tercio medio posterior con algunas calcificaciones. Corazón de tamaño conservado. Calcificaciones en válvula aórtica, mitral y arterias coronarias. Grandes vasos mediastínicos de trayecto y calibre normales. Placas de ateroma no calcificadas en aorta torácica. Linfonodos mediastínicos de tamaño conservado. No se observan lesiones óseas traumáticas ni destructivas. Masa con realce heterogéneo en el riñón izquierdo, mide 31 mm de diámetro.

Impresión:
Nódulos pulmonares indeterminados. Enfisema paraseptal. Pequeña placa pleural calcificada inespecífica. Ateromatosis aortocoronaria. Esclerosis calcificada de la válvula aórtica y mitral.